TOMOGRAFÍA COMPUTADA DE TÓRAX
DESCRIPCIÓN DE HALLAZGOS: Se logra adecuada opacificación de aorta torácica, con flap de disección que se identifica desde la union sinotubular en aorta ascendente hasta ambas iliacas. La aorta ascendente se presenta dilatada hasta 5 cm en su tercio medio, con un lumen verdadero de pequeño calibre. El flap se insinúa al origen del tronco arterial braquiocefálico derecho, carótida común izquierda y subclavia izquierda, sin compromiso de los vasos cervicales hacia distal. Identifico dos sitios de comunicación interlumen, el de mayor tamaño en el tercio distal de la aorta ascendente y otro en el istmo. Arco y aorta descendente de calibre normal. Importante hemopericardio, con signos de taponamiento cardiaco. En los cortes que incluyen abdomen se observa disección del origen de la arteria mesentérica superior. Tronco de la arteria pulmonar y sus ramas permeables. Corazón muestra hipertrofia del ventrículo izquierdo. Árbol tráqueo-bronquial principal permeable. Derrame pleural bilateral laminar mayor a derecha, asociado a condensaciones atelectasicas bilaterales. Tubo oro-traqueal a 5 cm de la carina. Edema en torno a ambas suprarenales. Engrosamiento de la pared de la vesícula biliar que podría estar en el contexto de patología inflamatoria, edema o neoplasia. En vena cava inferior hay nivel contraste-sangre, indicativo de taponamiento cardiaco.
IMPRESIÓN: Disección aortica tipo A, dilatación de aorta ascendente. Signos de taponamiento cardiaco por hemopericardio. Engrosamiento pared vesicular, se sugiere estudio histológico. .